TC DE TÓRAX

HALLAZGOS:
Examen técnicamente adecuado, con buena opacificación de la arteria pulmonar y sus ramas. No se observan defectos de llene endovasculares en el árbol arterial pulmonar compatibles con trombos. Tronco de la arteria pulmonar de 32 mm de diámetro. Relación VD/VI < 1. Grandes vasos mediastínicos sin alteraciones. No se observan linfonodos mediastínicos aumentados de tamaño. Cardiomegalia Superficies pleurales y pericardio sin alteraciones. Árbol traqueo-bronquial principal permeable. Pulmones adecuadamente insuflados, imágenes de condensación bibasales Ateromatosis cálcica de la aorta torácica. Alteraciones oseas concordantes con osteodistrofia renal. Aplastamiento de numerosos cuerpos vertebrales dorsales.

IMPRESIÓN:
Examen sin evidencias de tromboembolismo pulmonar Focos de condensación bibasales. Cardiomegalia.